Hallazgos:
Los signos de enfermedad intersticial con escasos elementos de fibrosis no han variado significativamente. No se observan nódulos pulmonares. Tráquea y bronquios principales permeables. No se observa linfonodos mediastínicos aumentado de tamaño. Leve enfisema paraseptal. Corazón tamaño normal. No se observa derrame pericárdico. Dilatación de la aorta ascendente y arco, sin cambios.

Impresión:
CA vesicular sin evidencia de diseminación intratorácica. Enfermedad pulmonar intersticial fibrosante con patrón indeterminado, sin cambios